HALLAZGOS:
Tráquea y bronquios principales permeables. Engrosamiento bronquial difuso. Han aparecido foco de vidrio esmerilado entre el segmento posterior y anterior del lóbulo superior derecho, asociados a nódulos centrolobulillares con atenuación en vidrio esmerilado y algunos con morfología de árbol en brote. Opacidades en vidrio esmerilado parcheadas de ambos lóbulos inferiores, inespecíficas, que impresionan en contexto de hipoinsuflación. No han aparecido focos de condensación. Atelectasias subsegmentarias de ambos lóbulos inferiores. Superficies pleurales sin alteraciones. Corazón de tamaño normal. Calcificaciones coronarias. Pericardio fino. Aorta torácica de calibre normal. Leve ateromatosis cálcica. Tronco pulmonar mide 26 mm. Catéter venoso doble lumen yugular derecho con extremo insinuado en vena cava inferior y catéter venoso central de inserción periférica derecho con extremo en vena cava superior. No se observan linfonodos aumentados de tamaño. Esqueleto torácico sin lesiones traumáticas ni destructivas. Hernia hiatal con ascenso del fondo gástrico y líquido ascítico sin cambios.

IMPRESIÓN:
Foco de vidrio esmerilado y nódulos centrolobulillares con aspecto de un compromiso inflamatorio - infeccioso en el LSD. Atelectasias subsegmentarias de ambos lóbulos inferiores Resto sin cambios significativos.